TC de tórax

Hallazgos:
Se logra adecuado contraste a nivel de arteria pulmonar y ramas segmentarias. No se observan defectos de llene sugerentes de trombos. Tronco de la arteria pulmonar de calibre normal, mide 27 mm a nivel de la bifurcación. Cámaras cardiacas de tamaño normal, sin desviación de septo y con relación VD/VI menor a 1. Grandes vasos mediastínicos de trayecto y calibre normal. Como variante anatómica se identifica un origen común de las arterias innominada y carótida izquierda. Árbol tráqueo-bronquial principal permeable. Han aumentado las opacidades en vidrio esmerilado bilaterales en ambos lóbulos superiores y lóbulo medio, asociado a leve engrosamiento septal interlobulillar. No se observan nódulos sospechosos. Superficies pleurales y pericardio sin alteraciones. Leve derrame pleural derecho y mínimo izquierdo, de similar cuantía. Adenopatía paracardíaca derecho de 10 mm, sin cambios. Signos de espondilodiscitis dorsal media, sin cambios. Acuñamiento de vértebra lumbar baja y secuelas de fractura esternal sin cambios.

Impresión:
Examen sin evidencias de tromboembolismo pulmonar. Leve aumento de compromiso parenquimatoso pulmonar bilateral de los lóbulos superiores y medio Derrame pleural leve a derecha y mínima izquierda, sin cambios. Resto sin cambios.